Informe de TC de tórax
Descripción de hallazgos: No se observa defectos de llene en el árbol arterial pulmonar compatibles con trombos. Tronco de la arteria pulmonar de 27 mm de diámetro. Cámaras cardiacas de tamaño conservado, con relación VD/VI < 1. Calcificaciones coronarias. Pericardio sin alteraciones. Extensas calcificaciones en la válvula aórtica. Dilatación aneurismática de la aorta ascendente hasta 48 mm. Catéter venoso yugular derecho con extremo distal en la unión del tronco venoso braquiocefálico derecho y vena innominada. No se observa linfonodos mediastínicos aumentados de tamaño. Moderado derrame pleural bilateral, con densidad cercana al agua. Árbol traqueo-bronquial principal permeable. No se observa nódulos sospechosos. Atelectasias pasivas de los lóbulos inferiores Sonda enteral con extremo distal avanzado a abdomen. Varices adyacentes al esófago distal. Esqueleto torácico sin lesiones traumáticas ni infiltrativas evidentes. Mínimo enfisema de partes blandas en línea media.
Impresión diagnóstica: Moderado derrame pleural bilateral. Aneurisma de la aorta ascendente. Ateromatosis cálcica coronaria.